Hallazgos: Tráquea y bronquios principales permeables. Compromiso pulmonar difuso caracterizado por aumento de la densidad en vidrio esmerilado. Extensas bronquiectasias y bronquioloectasias por tracción, y opacidad reticular fina de distribución preferente periférica. Aorta y arteria pulmonar de calibre normal. Esófago torácico dilatado y con nivel hidroaéreo. Calcificaciones en el arco aórtico y las arterias coronarias. No hay derrame pleural ni pericárdico significativos. No hay evidencias de neumotórax. Al comparar con estudios previos disponibles, el último del 14 de Enero, no hay variación significativa en tanto al compromiso pulmonar. Colapso de la plataforma vertebral superior del cuerpo D8, asociado a esclerosis, compatible con fractura no reciente.
Impresión: Fibrosis pulmonar secundaria a esclerodermia, que ha permanecido estable al comparar con estudios previos, no observo focos de consolidación asociados.